TC de tórax
Hallazgos: Vía aérea principal permeable, con secreciones en el lumen de la tráquea. Tubo traqueal a 47 mm de la carina. Bandas atelectásicas bibasales. No se observa focos de condensación ni nódulos pulmonares sospechosos. No se observa derrame pleural. Grandes vasos mediastínicos permeables y de calibre conservado. Corazón de tamaño normal. No se observa derrame pericárdico. Catéter yugular derecho con extremo distal insinuado en vena cava superior. No se identifica adenopatías mediastínicas. Sonda enteral avanzada a abdomen. Esqueleto torácico sin lesiones de tipo infiltrativo.
Impresión: Sin hallazgos significativos.